Hallazgos: El tubo traqueal se encuentra en situación baja insinuado hacia el bronquio fuente derecho. Tráquea y bronquios permeables. Condensación y disminución de volumen en ambos lóbulos inferiores, levemente mayor a derecha. Leve derrame pleural izquierdo. No se observan nódulos pulmonares. Grandes vasos de configuración y calibre normal. Calcificaciones parietales aórticas y en arterias coronarias. Calcificaciones en la válvula aórtica. Corazón de tamaño normal. No se observan linfonodos mediastínicos o hiliares aumentados de tamaño.
Impresión: Condensación en ambos lóbulos inferiores. Leve derrame pleural izquierdo. Ateromatosis aórtica y de arterias coronarias.